Hallazgos: Árbol traqueobronquial principal permeable. Pulmones parcialmente insuflados, sin imágenes de condensación Imagen nodular cilíndrica en lóbulo medio, que puede corresponder a impactación mucosa bronquial o un linfonodo intrapulmonar (imagen 167). Opacidad nodular algo irregular, de 6 mm en segmento apical del lóbulo superior derecho (imagen 57 de la serie 4). Atelectasias subsegmentarias en lóbulo medio y língula. Superficies pleurales y pericardio sin alteraciones. Corazón de tamaño normal. Tenues calcificaciones en vasos coronarios. Grandes vasos mediastínicos de calibre y trayecto conservados. Leve cantidad de placas parietales calcificadas en aorta. Esqueleto torácico sin lesiones de aspecto infiltrativo evidentes.
Impresión: Pequeño nódulo pulmonar derecho de naturaleza indeterminada. Ateromatosis aortocoronaria.